Tomografía computada de tórax

Hallazgos:
Examen técnicamente adecuado, con buena opacificación de la arteria pulmonar y sus ramas. Defecto de llenado central en la rama arterial para el segmento anterior del lóbulo superior izquierdo. Tronco de la arteria pulmonar de calibre normal, mide 28 mm de diámetro a nivel de la bifurcación. Leve dilatación del ventrículo derecho, con una relación VD/VI mayor a 1. Grandes vasos mediastínicos de calibre y trayecto normales. Ateromatosis cálcica aórtica. No se observa derrame pleural ni pericárdico. Árbol traqueo-bronquial principal permeable. Extensas opacidades en vidrio esmerilado bilaterales, mayores a izquierda donde comprometen todo los segmentos pulmonares, con algunas áreas condensantes, de predominio peribroncovascular. Retículo periférico bilateral, asociado a panalización de predominio basal y bronquiectasias-bronquiolectasias por tracción. Linfonodos paratraqueales inferiores y prevasculares prominentes, ninguno de ellos mayores 10 mm. Esqueleto torácico sin lesiones de aspecto agresivo. espondilosis dorsal. Hernia hiatal por deslizamiento. Divertículos de colon no complicados.

Impresión:
Tromboembolismo pulmonar agudo en la rama para el segmento anterior del lóbulo superior izquierdo, con leve dilatación del VD, pudiendo reflejar sobrecarga ventricular. Enfermedad intersticial difusa fibrosante, con opacidades en vidrio esmerilado bilaterales, de probable origen inflamatorio - Infeccioso. Hallazgos inespecíficos para neumonía COVID-19. Ateromatosis aórtica. Espondilosis dorsal. Hernia hiatal. Divertículos de colon no complicados.